TOMOGRAFÍA COMPUTADA DE TÓRAX
HALLAZGOS: El derrame pleural derecho no ha variado significativamente con respecto a tomografía previa. Persiste la condensación casi completa del lóbulo inferior derecho. Se observa discreto aumento de grosor y realce de las hojas pleurales a derecha con el medio de contraste. Finas bandas atelectásicas en el lóbulo inferior izquierdo. Cámaras cardíacas de tamaño normal. No se observa derrame pericárdico. No se observa linfonodos mediastínicos aumentados de tamaño. Línea venosa en aurícula derecha. Se ha retirado el drenaje pleural.